TC de tórax

Descripción de hallazgos:
Vía aérea principal permeable. No se observa focos de condensación ni nódulos pulmonares mayores de 4 mm. No se observa derrame pleural. Grandes vasos mediastínicos permeables y de calibre normal. Corazón de tamaño normal. Linfonodos mediastínicos de tamaño normal. No se observa adenopatías hiliares ni axilares. Escaso tejido tímico en el mediastino anterior. Pequeña hernia diafragmática posterior derecha con contenido adiposo. Esqueleto torácico sin lesiones destructivas.

Impresión diagnóstica:
Sin hallazgos significativos.